TC de tórax

Hallazgos:
Tráquea y bronquios principales permeables. Bandas pleuroparenquimatosas retractiles en ambos vértices, bulas en vértice izquierdo. Finas atelectasias subsegmentarias en língula y lóbulo inferior izquierdo. No se observan focos de condensación. Mínimo enfisema centro lobulillar. Nódulo de 5 mm en segmento posterior del lóbulo superior derecho (imagen 118). Pleura y pericardio sin alteraciones. Corazón de tamaño normal. No se identifican linfonodos mediastínicos e hiliares mayores a 10 mm. Hernia de Bochdalek derecha con contenido adiposo. Nódulo tiroideo izquierdo de 4 mm. Fracturas costales derechas bajas consolidadas.

Impresión:
Nódulo en lóbulo superior derecho, de naturaleza indeterminada. Nódulo tiroideo izquierdo.